Informe de TC de tórax

Hallazgos:
Examen técnicamente adecuado, con buena opacificación de la arteria pulmonar y sus ramas. No se observa defectos de llene en el árbol arterial pulmonar compatibles con trombos. Tronco de la arteria pulmonar de 26 mm de diámetro. Cámaras cardiacas de tamaño conservado, con relación VD/VI < 1. Leve a moderado derrame pericárdico. Catéter venoso central yugular derecho, con extremo distal en vena cava superior. No se observa linfonodos mediastínicos aumentados de tamaño. Derrame pleural leve a derecha y laminar a izquierda. Árbol traqueo-bronquial principal permeable. Tubo endotraqueal con extremo distal a 39 mm de la carina. Secreciones en el lumen de la tráquea y bronquio fuente derecho. Atelectasia cicatricial parcial del lóbulo superior derecho. En comparación con estudio previo, se observa resolución prácticamente completa de los focos de condensación y del empedrado, persistiendo algunas bandas parenquimatosas curvilíneas subpleurales de predominio basal y vidrio esmerilado con menor extensión y densidad, de distribución predominantemente periférico y hacia los lóbulos superiores. Sonda enteral con extremo distal en estómago.

Impresión diagnóstica:
Examen sin evidencias de tromboembolismo pulmonar. Significativo menor compromiso pulmonar multifocal, con resolución de los focos de condensación. Derrame pleural leve a derecha y laminar a izquierda. Leve a moderado derrame pericárdico.